Hallazgos:
Examen técnicamente adecuado, con buena opacificación de la arteria pulmonar y sus ramas. Se identifican defectos de llene centrales y periféricos compatibles con tromboembolismo agudo en ambas arterias lobares inferiores, todas las arterias segmentarias de ambos lóbulos inferiores y segmentaria lingular. Tronco de la arteria pulmonar de 22 mm de diámetro, de similar diámetro que la aorta ascendente. Cámaras cardiacas derecha de tamaño aumentado con relación VD/VI mayor 1, con rectificación del tabique interventricular y reflujo del medio de contraste hacia la vena cava inferior intrahepática. Resto de los grandes vasos mediastínicos sin alteraciones significativas. No se observan linfonodos mediastínicos aumentados de tamaño. No se identifica derrame pleural. Pericardio sin alteraciones. Árbol traqueo-bronquial principal permeable. Pulmones hipoinsuflados con opacidades en vidrio esmerilado y condensaciones, difusas, bilaterales de predominio periférico y en los lóbulos inferiores. Asociada a atelectasias lineales en los lóbulos inferiores. No se identifican nódulos pulmonares mayores de 5 mm de diámetro. Esqueleto torácico sin lesiones traumáticas o destructivas evidentes. Glándula tiroides aumentada tamaño.

Impresión diagnóstica:
Tromboembolismo pulmonar agudo bilateral y multisegmentario, con signos de sobrecarga ventricular derecha. Opacidades pulmonares en vidrio esmerilado y condensaciones difusas, parcheadas y bilaterales que pueden estar en contexto de un proceso inflamatorio/infeccioso, con patrón indeterminado para COVID19. Aumento de tamaño tiroideo.